Tomografía computada de tórax

Descripción de hallazgos:
Árbol tráqueo-bronquial principal permeable. Grandes vasos mediastínicos de calibre normal, con variante anatómica (arteria subclavia derecha aberrante). Placas de ateroma calcificadas en cayado aórtico, arterias coronarias y arteria subclavia. Pulmones bien insuflados, con escasas imagenes de enfisema centrolobulillar bilateral distribuido fundamentalmente en los lóbulos superiores. Opacidad irregular en el ápice del lóbulo superior derecho de aspecto cicatricial. Dos nódulos calcificados en segmento anterior del lóbulo superior derecho el mayor de ellos mide 5 mm. Nódulo sólido de 9 mm en lóbulo inferior derecho, de contorno discretamente lobulado. Pequeño nódulo calcificado del lóbulo superior izquierdo. Calcificación pleural calcificado de hasta 7 mm en el segmento medial del lóbulo medio y lóbulo inferior derecho. No se observa derrame pleural. Linfonodos mediastínicos y del hilio derecho calcificados, de tamaño normal. Nodulo tiroideo izquierd hipodenso de 15 mm de diámetro. Corazón de tamaño normal. Derrame pericárdico leve. Espondilosis dorsal.

Impresión:
Nódulo pulmonar solido en lóbulo inferior derecho de naturaleza indeterminada. Enfisema pulmonar. Opacidad apical del lóbulo superior derecho de aspecto cicatricial, asociado a nodulos pulmonares y linfonodos mediastínicos e hiliar derecho calcificados, compatibles con secuelas de TBC pulmonar. Ateromatosis de cayado aórtico, arterias coronarias y subclavia. Arteria subclavia derecha aberrante